Tomografía computada de tórax
Hallazgos: Tráquea y bronquios principales permeables y de calibre normal. Secreciones en bronqui principal derecho. Enfisema centrolobulillar y paraseptal, predominante en ambos lóbulos superiores. Se mantienen opacidades reticulares con áreas de atenuación en vidrio esmerilado distribuidas en los segmentos posteriores de ambos campos pulmonares, asociadas a engrosamiento septal interlobulillar en ambos lóbulos inferiores. Bronquiolectasias bibasales Pequeños nódulos pulmonares calcificados sin variación. Extensa ateromatosis de la aorta torácica y de arterias coronarias. Corazón aumentado de tamaño. Ateromatosis de arterias coronarias. No se observan linfonodos mediastínicos aumentados de tamaño. Minimo derrame pleural bilateral. Imágenes hipodensas en ambos riñones, de aspecto quístico, la mayor de 26 mm a derecha. Disminución de grosor del parénquima renal izquierdo en forma difusa. Lesiones focales hipodensas hepática de 12 mm, de aspecto quístico.
Impresión: Enfisema pulmonar asociado a fibrosis cortical basal. Leve derrame pleural bilateral. Ateromatosis aórtica severa y de arterias coronarias. Signos de daño renal crónico a izquierda. Quistes renales y hepáticos.